Informe de TC de tórax
Antecedentes clínicos: Obs enfermedad pulmonar difusa. Síndrome tusígeno.
Hallazgos: Tráquea y bronquios permeables. Algunas secreciones bronquiales. Parénquima: Nódulo de 6 mm en el lóbulo inferior derecho de contorno bien delimitado (imagen 210). No se observan signos de enfermedad pulmonar intersticial focos de condensación. Pleura normal. Aorta torácica y arteria pulmonar de calibre conservado. Corazón normal. Linfonodos hiliares y mediastínicos tamaño normal. Esófago sin lesiones. Estructura ósea: Leve cambios degenerativos. Pared torácica sin hallazgos.
Impresión diagnóstica: Sin evidencia de enfermedad pulmonar intersticial. Pequeño nódulo pulmonar inespecífico.